Informe de TC de tórax

Hallazgos:
Leve a moderado derrame pleural izquierdo, asociado a condensación atelectásica en el lóbulo inferior. Condensación en el segmento superior del lóbulo inferior izquierdo que puede ser de origen neumónico. En hemitórax derecho no se observan hallazgos significativos. Grandes vasos de configuración y calibre conservado. Corazón de tamaño normal. No se observa linfonodos hiliares o mediastínicos aumentados de tamaño.

Impresión:
Condensación en el lóbulo inferior izquierdo. Derrame pleural izquierdo.